Hallazgos:
Arbol traqueobronquial principal permeable. En comparación a examen previo han desaparecido las condensaciones siendo reemplazadas por áreas de vidrio esmerilado de predominio peribronquial mayor a derecha y en los lóbulos superiores. Se observan áreas lineales en vidrio esmerilado bibasales sugerentes de atelectasias. Superficies pleurales y mediastínicas sin alteraciones. Corazón de tamaño normal. Grandes vasos mediastínicos de calibre y trayecto conservados. El tronco de la arteria pulmonar mide 25 mm. La aorta ascendente mide 30 mm y la descendente 34 mm respectivamente. Disminución de tamaño de las adenopatías mediastínicas. Esqueleto torácico sin alteraciones. Aumento de tamaño de una adenopatías axilar izquierda que mide hasta 15 mm en su eje corto.

Impresión diagnóstica:
Remisión de las condensaciones pulmonares y de las adenopatías mediastínicas. Adenopatías axilares.